Descripción de hallazgos: Vía aérea principal permeable. No se observa focos de condensación. Nódulo de 4 mm en el segmento basal anteromedial del lóbulo inferior izquierdo (imagen 202). Leve elevación del hemidiafragma derecho. No se observa derrame pleural. Superficie pleural lisa. Grandes vasos mediastínicos permeables. Arteria subclavia derecha aberrante, como variante anatómica. Corazón de tamaño normal, sin derrame pericárdico. No se observa adenopatías mediastínicas. Esqueleto torácico sin lesiones de tipo infiltrativo.
Impresión: Pequeño nódulo pulmonar del lóbulo inferior izquierdo de naturaleza indeterminada.